INFORME DE TC DE TÓRAX
HALLAZGOS: Tubo traqueal orientado al bronquio fuente derecho. Condensación en ambos pulmones que comprometen los lóbulos inferiores y el lóbulo superior derecho. Densidades nodulares centro-lobulillares en vidrio esmerilado en el lóbulo superior derecho. Leve derrame pleural bilateral. Aorta torácica de calibre conservado. El tronco de la arteria pulmonar principal mide 31 mm. aproximadamente. Corazón aumentado de tamaño. Pericardio sin alteraciones. Linfonodos hiliares y mediastínicos normal.
IMPRESIÓN DIAGNÓSTICA: Condensación pulmonar bilateral mayor a derecha que plantean el diagnóstico diferencial con edema pulmonar. Leve derrame pleural. Cardiomegalia. Aumento de calibre del tronco de la arteria pulmonar. Tubo traqueal insinuado al bronquio fuente derecho.